TC DE TÓRAX
DESCRIPCIÓN DE HALLAZGOS: Árbol traqueo-bronquial principal permeable. Imagen de densidad aérea de 8 mm adyacente a la pared posterior de la tráquea superior, compatible con divertículo traqueal. Pequeño nódulo de 3 mm en el segmento basal posterior del lóbulo inferior izquierdo (imagen 164). No se observa nódulos sospechosos. Superficie pleural y pericardio sin alteraciones. Corazón de tamaño normal. Grandes vasos mediastínicos de trayecto y calibre normales, permeables. No se observa linfonodos mediastínicos aumentados de tamaño. Hernia hiatal con ascenso de la unión gastroesofágica y fondo gástrico hacia el tórax. Esqueleto torácico sin lesiones traumáticas ni infiltrativas evidentes.
IMPRESIÓN DIAGNÓSTICA: Hernia hiatal.